Tomografía computada de tórax
Descripción de hallazgos: Tráquea y bronquios principales permeables. Nódulo parietal traqueal posterolateral izquierdo de 8 mm, con protrusión al lumen, con densidad de aproximadamente 40 UH, que persiste en adquisición post-tos. No se observan imágenes de condensación ni nódulos pulmonares de morfología sospechosa. Trazas de enfisema centrolobulillar. Pequeño nódulo de 3 mm en el segmento superior del lóbulo inferior derecho (Imagen 149). Superficies pleurales y pericardio sin alteraciones. Corazón de tamaño normal. Como variante anatómica, se identifica una arteria subclavia derecha aberrante. El resto de los grandes vasos mediastínicos de trayecto y calibre normales. Discretas placas de ateroma calcificadas aórticas y en arterias coronarias. No se observa linfonodos mediastínicos aumentados de tamaño. Esqueleto torácico sin lesiones traumáticas ni infiltrativas evidentes. Lesión esclerótica en quinto arco costal derecho, de aspecto no agresivo.
Impresión: Mínimo enfisema pulmonar. Lesión nodular traqueal, inespecífica, que se sugiere evaluar dirigidamente. Ateromatosis aortocoronaria.